Informe de TC de tórax
Hallazgos: Tráquea y bronquios principales de bifurcación de calibre normal, permeables. No se identifican lesiones nodulares pulmonares ni áreas de condensación. Superficies pleurales sin engrosamientos o derrame. Corazón de tamaño y configuración normales. Arteria pulmonar de calibre normal. Aorta de calibre y trayecto normales. Vena cava superior y troncos vasculares supraaórticos de calibres conservados. No se identifican adenopatías mediastínicas ni axilares. Porción visible de glándula tiroides y esófago sin lesiones. No se identifican lesiones óseas de carácter destructivo.
Impresión: Examen sin hallazgos de significado patológico.